Tomografía computada de tórax

Descripción de hallazgos:
Árbol tráqueo-bronquial principal permeable. Escasas imágenes de impactacion mucosa bronquiolar. Grandes vasos mediastínicos de trayecto y calibre normal. Sin imágenes de condensación ni nódulos. No se observa derrame pleural. No se observa linfonodos mediastínicos aumentados de tamaño. Corazón de tamaño normal.

Impresión:
Examen sin hallazgos de significado patológico.